Descripción de hallazgos:
Se obtiene contraste adecuado de la arteria pulmonar y sus ramas. El tronco de la arteria pulmonar tiene un calibre discretamente aumentado (3 cm.). En la rama segmentaria para el segmento basal posterior del lobulo inferior izquierdo se observa un pequeño defecto de llene previo a la bifurcación, sospechoso de trombo. La relación ventrículo derecho-ventrículo izquierdo es menor a 1. El compromiso pulmonar difuso con elementos de fibrosis no presenta variaciones significativas, sin embargo, en el segmento superior del izquierdo se ha agregado un foco de relleno alveolar con broncograma aereo. El árbol bronquial se observa permeable. Aorta con abundantes placas calcificadas en sus paredes. Linfonodos mediastínicos discretamente aumentados de tamaño sin cambios significativos con respecto a tomografía previa. Los tres pequeños nódulos descritos en examen previo en el segmento posterior del lóbulo superior derecho, segmento ápico posterior del lóbulo superior izquierdo y segmento superior del lóbulo inferior izquierdo no presentan variaciones (3 mm. de diámetro).

Impresión:
Imagen sospechosa de TEP segementario en el lóbulo inferior izquierdo. Enfermedad pulmonar difusa con patrón compatible con UIP sin cambios. Aparición de un foco de condensación en el segmento superior del lóbulo inferior izquierdo que puede corresponder a un cuadro neumónico asociado. Pequeños nódulos pulmonares de naturaleza indeterminada, sin cambios